TC de tórax

Descripción de hallazgos:
Árbol traqueo-bronquial principal permeable. Opacidades en vidrio esmerilado mal definidas, de predominio peri bronco vascular y opacidades reticulares periféricas, asociado a algunas bronquiolectasias por tracción de predominio de los lóbulos inferiores, sin panal, ni gradiente ápico basal. No se observan condensaciones ni nódulos sospechosos de malignidad. Superficies pleurales y pericardio sin alteraciones. Corazón de tamaño normal. Leve dilatación del arco aórtico y aorta descendente, con algunas calcificaciones parietales en el arco aórtico, Imagen calcificada en el lumen del aspecto más superior de la aorta descendente No se observan linfonodos mediastínicos mayores a 10 mm. Esqueleto torácico sin lesiones traumáticas ni destructivas.

Impresión:
Signos de enfermedad intersticial difusa, con vidrio esmerilado y fibrosis, que puede corresponder a una NSIP variante fibrosa o a una neumonitis por hipersensibilidad Los hallazgos descritos son indeterminados para Covid 19 Leve dilatación aneurismática del arco aórtico y aorta descendente. Ateromatosis aórtica. Dudosa imagen densa en el lumen de la aorta descendente, que pudiera corresponder a placa de ateroma calcificada en el contexto de una disección aórtica.